TC de tórax

Hallazgos:
Tráquea y bronquios principales permeables, pequeños engrosamientos nodulares de 3 mm de espesor en la tráquea alta, más evidentes que en estudio previo. La lesión de lóbulo inferior derecho en relación a la línea de sutura actualmente se ve representado por una masa de 33 mm, de mayor tamaño que en estudio previo. Cicatrices con material de sutura en lóbulos superior e inferior derechos. Nódulos pulmonares de hasta 6 mm (imagen 208, 222, 228 ) y otros de menor tamaño, los que no han variado. Corazón y estructuras vasculares del mediastino de calibre y trayecto normal. No se demostró adenopatías hiliares o mediastínicas. No hay derrame pleural ni pericárdico. En la estructura ósea no se demostró alteraciones significativas.

Impresión diagnóstica:
Masa pulmonar de lóbulo inferior derecho, de mayor tamaño. Pequeños engrosamientos nodulares de la pared traqueal, más evidentes que en estudio previo. Otros nódulos pulmonares han permanecido estables.